Tomografía computada de tórax
Hallazgos: Tráquea y bronquios permeables, de calibre normal. Múltiples focos de condensación de distribución preferentemente peribronquiales en los lóbulos superiores y extensa condensación de ambos lóbulos inferiores mayor a derecha. Derrame pleural izquierdo laminar. Grandes vasos de configuración y calibre conservado. Corazón de tamaño normal. Pericardio sin alteraciones. Adenopatías hiliares bilaterales y mediastínicas, posiblemente reactivas. Adenopatía cervical inferior derecha de 10 mm. No se observa alteraciones radiológicas en la pared torácica.
Impresión: Hallazgos compatibles con neumonia multifocal. Derrame pleural izquierdo laminar.